INFORME DE TC DE TÓRAX
HALLAZGOS: Tráquea y bronquios permeables, de calibre conservado. Parénquima pulmonar sin focos de condensación o signos enfermedad intersticial. No se observan nódulos pulmonares sospechosos. Aorta torácica y arteria pulmonar de calibre conservado. Corazón de tamaño normal. No se observan adenopatías hiliares o mediastínicas. Estructura ósea sin lesiones. Ganglio axilar izquierdo calcificado.
IMPRESIÓN: Examen sin hallazgos significativos.